Informe de TC de tórax

Hallazgos:
Traquea y bronquios principales permeables. Persiste aumento de grosor de grosor de paredes bronquiales, mayor en el lóbulo superior derecho. Lobectomía superior izquierda. Se ha mantenido sin cambios el patrón en mosaico de perfusión descrito en ambos campos pulmonares. Persiste foco de enfisema centrolobulillar y paraseptal en el segmento basal medial del lóbulo inferior derecho sin cambios. Engrosamiento liso de septos interlobulillares del LSD y LII de aspecto inespecífico. Los nódulos sólido y en vidrio esmerilado descritos en el segmento apical del LSD se han mantenido sin cambios en este control. No han aparecido nuevos nódulos. Grandes vasos mediastínicos de trayecto y calibre normal. No se observa derrame pleural. No se observa linfonodos mediastínicos aumentados de tamaño. Corazón de tamaño normal. Aerobilia y leve dilatación de la vía biliar extrahepática. Fractura antigua arco posterior 6ª costilla izquierda.

Impresión:
Estudio sin cambios respecto a examen previo.